TC DE TÓRAX
HALLAZGOS: Vía aérea principal permeable. No se observa focos de condensación ni nódulos pulmonares de aspecto sospechoso. No se observa derrame pleural. Grandes vasos mediastínicos permeables y de calibre conservado. Corazón de tamaño normal, no se observa derrame pericárdico. No se observa adenopatías. Esqueleto torácico sin lesiones traumáticas o infiltrativas.
IMPRESIÓN DIAGNÓSTICA: Sin evidencias de diseminación secundaria.